TC de tórax
Hallazgos: Aorta torácica de calibre y trayecto conservados en todos sus segmentos. Se observa discreta dilatación inmediatamente distal al istmo aórtico, donde se identifica la presencia de una comunicación tipo ductus arterioso persistente, de morfología cónica con base aórtica, cuyas medidas estimadas son: Diámetro del ostium en arteria pulmonar: 5,6 x 4,2 mm. Diámetro de la base en aorta: 17,5 x 24 mm (revisar serie 15, imagen número 7). Longitud: 10 mm Medidas de la aorta: Segmento Medida (mm) Anillo valvular aórtico 27 x 23 Porción sinusal 30 Unión sino-tubular 26 Aorta ascendente 31 Arco aórtico 28 Istmo (pre ductus) 26 Aorta descendente (post ductus) 22 Tronco de la arteria pulmonar de calibre levemente aumentado, mide 30 mm de diámetro. Corazón de tamaño normal. No se observan adenopatías mediastínicas ni hiliares. Vía aérea central permeable. No se observan focos de condensación ni nódulos sospechosos. Nódulo poligonal de 3 mm adyacente a la cisura mayor derecha (imagen 144), con características de un linfonodo pulmonar. No se identifica derrame pleural ni pericárdico. No se observan lesiones óseas traumáticas ni infiltrativas en el esqueleto torácico.
Impresión: Ductus arterioso persistente tipo cónico de base aórtica (tipo A).